Tomografía computada de tórax
Hallazgos: Examen limitado por artefacto de movimiento. En estas condiciones adecuado contraste a nivel de arteria pulmonar y ramas segmentarias. No se observan defectos de llene sugerentes de trombos. Arteria pulmonar a nivel de la bifurcación mide 3.5 cm. Cardiomegalia. VD/VI menor a 1. Árbol tráqueo-bronquial principal permeable. Grandes vasos mediastínicos de trayecto y calibre normal. algunas placas ateromatosas calcicas parietales en arco aortico, no estenoticas. Pulmones bien insuflados, sin imágenes de condensación ni nódulos. No se observa derrame pleural. No se observa linfonodos mediastínicos aumentados de tamaño. Ascenso de hemidiafragma derecho. Numerosas lesiones osteolitiscas, de pequeño tamaño, con patron permeativo, de aspecto agresivo, comprometiendo cuerpos vertebrales dorsales a nivel multisegmentario. Fracturas por aplastamiento a un nivel aproximado de 7° y 9° cuerpo vertebral. Fracturas de aspecto antiguo en aspecto posterior de 7° - 9° - 10° - 11° arcos costales derechos y de 5° - 10° y 11° arco izquierdo. Al menos dos nodulos tiroideos, el de mayor tamaño mide 10 mm, a derecha.
Impresión: Signos de hipertension pulmonar. Cardiomegalia. Enfermedad ateromatosa calcica de aorta toracica. Ascenso de hemidiafragma derecho. Numerosas lesiones liticas de aspecto agresivo en columna dorsal, considerar mieloma multiple en diagnostico diferencial. Correlacionar con antecedentes clinicos. Fracturas por aplastamiento a un nivel aproximado de 7° y 9° cuerpo vertebral. Fracturas de aspecto antiguo en aspecto posterior de arcos costales bilaterales. Nodulos tiroideos.